Hallazgos:
Tubo traqueal bien posicionado. Tráquea y bronquios principales permeables. Pulmones escasamente insuflados con atelectasia pasiva compresiva de los segmentos basales de ambos lóbulos inferiores. Engrosamiento de los septos interlobulillares, liso, más evidente en lóbulos superiores. Leve derrame pleural bilateral. Silueta cardíaca de tamaño normal. Calcificación severa de los vasos coronarios, calcificación leve del arco aórtico. Vía venosa yugular derecha e izquierda, ambas con extremo en vena cava superior. Elevación de ambos hemidiafragmas. No observo neumotórax. Dos sondas enterales por esófago torácico con extremo dirigido hacia abdomen. Cambios postquirúrgicos con material de osteosíntesis en vértebras cervicales bajas y segmento dorsolumbar.

Impresión:
Leve derrame pleural bilateral, extensas atelectasias pasivas compresivas basales. Signos de edema pulmonar. Ateromatosis aortocoronaria.